Descripción de hallazgos: Mínima dilatación de la aorta ascendente, que alcanza un calibre máximo de 41 mm. Restantes segmentos de la aorta torácica de calibre normal. Presenta leve calcificación parietal, siendo mínimas en el segmento ascendente y porción sinusal. Troncos vasculares supraaórticos de configuración habitual, con mínimas calcificaciones parietales en sus orígenes. Corazón de tamaño normal. Calcificaciones en vasos coronarios. Tronco de la arteria pulmonar de calibre normal. Pericardio un fino, sin derrame. Distancia mínima del borde posterior del esternón a la pared del VD de 20 mm. No se observa derrame pleural. Parénquima pulmonar sin imágenes de condensación ni nódulos de aspecto sospechoso. No se observan adenopatías mediastínicas. Esqueleto torácico sin lesiones agresivas evidentes.
Impresión: Leve ateromatosis aórtica y de vasos supraaórticos, con mínima calcificación parietal en aorta ascendente. Ateromatosis de vasos coronarios.